Informe de TC de tórax
Descripción de hallazgos: Tráquea y bronquios principales permeables y de calibre conservado. No se observan focos de condensación ni nódulos pulmonares. Grandes vasos de configuración y calibre conservado. Corazón de tamaño normal. No se observa linfonodos hiliares o mediastínicos aumentados de tamaño. Glándulas suprarrenales normales.
Impresión diagnóstica: Examen sin hallazgos significativos.